TC de tórax

Descripción de hallazgos:
Árbol tráqueo-bronquial principal permeable. Han aparecido numerosos nódulos sólidos pulmonares bilaterales, de bordes bien definidos, de hasta 6 mm, el mayor de ellos en el LII (imagen 92). Pequeña bandas atelectásicas subsegmentarias en lóbulos inferiores. No se observa derrame pleural. No se observa linfonodos mediastínicos aumentados de tamaño. Grandes vasos mediastínicos de trayecto y calibre normal. Circulación colateral venosa por trombosis crónica en relación al trayecto del catéter de quimioterapia en vena subclavia y tronco braquicefálico. Corazón de tamaño normal. Reservorio de quimioterapia izquierdo con extremo distal del catéter insinuado en VCS. No se observan lesiones óseas destructivas. Lesión hipodensa en riñón izquierdo.

Impresión diagnóstica:
Aparición de nódulos pulmonares bilaterales compatibles con metástasis. Resto del examen sin cambios con respecto a estudio previo.